Informe de TC de tórax
Descripción de hallazgos: Árbol traqueo-bronquial principal permeable. Pulmones adecuadamente insuflados, sin imágenes de condensación ni nódulos sospechosos. Superficies pleurales y pericardio sin alteraciones. Corazón de tamaño normal. Calcificaciones coronarias. Grandes vasos mediastínicos de trayecto y calibre normales. No se observan linfonodos adenopatías mediastínicas. Espondilosis dorsal, no se identifican lesiones óseas de aspecto agresivo. Contenido denso gástrico.
Impresión: Examen sin hallazgos patológicos. Ateromatosis coronaria.